Informe de TC de tórax

Hallazgos:
Árbol traqueobronquial principal permeable. Persiste leve engrosamiento de las paredes bronquiales en forma difusa. Enfisema pulmonar paraseptal leve. Disminución de tamaño y densidad de las aéreas de vidrio esmerilado peribroncovascular bilaterales así como de los focos de condensación nodulares asociados. A modo de ejemplo, el mayor en el segmento posterior del lóbulo superior derecho, que medía 21 mm actualmente no supera los 3 mm. Estabilidad de los pequeños nódulos pulmonares de predominio subpleurales, de hasta 8 mm, de predominio en los lóbulos inferiores. Material de sutura en los lóbulos inferiores asociado a opacidades parcialmente calcificadas de aspecto residual, sin cambios. No se observa derrame pleural ni pericárdico. Corazón de tamaño normal. Calcificaciones en arterias coronarias. Arteria pulmonar de 27 mm. Aorta de calibre normal, con placas de ateroma calcificadas parietales en arco y origen de troncos supraaórticos. Linfonodos calcificados mediastínicos e hiliares, sin cambios. No se han aparecido adenopatías mediastínicas. No se evidencia lesiones óseas infiltrativas. Secuelas de fracturas costales anteriores bilaterales.

Impresión:
Disminución significativa de las opacidades en vidrio esmerilado asociadas y de las condensaciones nodulares bilaterales, denotando un origen inflamatorio. Estabilidad de los restantes pequeños nódulos pulmonares bilaterales, de naturaleza indeterminada. Ateromatosis aortocoronaria.